TC de tórax
Descripción de hallazgos: Árbol traqueo - bronquial permeable. No se observan imágenes de condensación. Nódulo sólido de 5 mm, alargado, en el segmento lateral del lóbulo medio (Imagen 71). Superficie pleural y pericardio sin alteraciones. Corazón de tamaño normal. Grandes vasos mediastínicos de calibre y trayecto normal. No se observan linfonodos mediastínicos aumentados de tamaño. Esqueleto torácico sin lesiones destructivas o traumáticas actuales. Pequeña hernia diafragmática izquierda de contenido adiposo.
Impresión: Nódulo sólido del lóbulo medio de carácter indeterminado. Se sugiere controlar.